Hallazgos:
Vía aérea principal permeable, con algunas secreciones en la tráquea y los bronquios fuentes. Traqueostomía bien posicionada. Ha aparecido leve derrame pleural bilateral, algo mayor a derecha. Atelectasia casi completa del lóbulo inferior derecho y parcial del lóbulo inferior izquierdo. Catéter de diálisis con extremo distal en aurícula derecha. Sonda enteral avanzada a abdomen. Aumento de volumen y densidad de las partes blandas de la región cervical anterior, con leve cantidad de líquido y pequeñas burbujas de gas, compatible con cambios postquirúrgicos. Dos drenajes en el lecho quirúrgico. Linfonodos mediastínicos de hasta 10 mm. Grandes vasos del mediastino permeables. Extensas placas de ateroma parcialmente calcificadas aórticas. Corazón aumentado de tamaño. Calcificaciones coronarias. Catéter en vena cava inferior, con extremo distal en aurícula derecha. Resto sin cambios significativos.